TOMOGRAFÍA COMPUTADA DE TÓRAX

HALLAZGOS:
Tráquea y bronquios principales permeables Bronquiectasias y densidades lineales de aspecto cicatricial en el segmento posterior del lóbulo superior derecho y superior del lóbulo inferior derecho. Nódulo con densidad de partes blandas, de 11 mm de diámetro en el segmento apical de lóbulo superior derecho y otro de 12 mm en el segmento superior del lóbulo inferior izquierdo, este último con finos septos que contactan la superficie pleural. Quiste polilobulado de 28 mm de diámetro en el segmento basal anteromedial del lóbulo inferior izquierdo, con contenido líquido. Grandes vasos mediastínicos de trayecto y calibre normales. Corazón de tamaño normal.

IMPRESIÓN DIAGNÓSTICA:
Nódulos pulmonares de naturaleza indeterminada. Quiste del lóbulo inferior izquierdo Lesiones de aspecto cicatricial en el lóbulo superior e inferior derecho.